Informe de TC de tórax
Hallazgos: Artefacto por movimiento respiratorio. Tráquea y bronquios principales permeables. Pequeños nódulos pulmonares bilaterales estables en tamaño, algunos con características morfológicas sugerentes de linfonodo pulmonar. Superficies pleurales y pericárdicas sin alteraciones. Corazón de tamaño conservado. Grandes vasos mediastínicos de calibre y trayecto conservado. Adenopatías epipericárdicos derechos de 11 y 6 mm de diámetro menor, de sin cambios significativos (Previo 10 y 5 mm). Lesiones óseas de cuerpos vertebrales dorsales T9 y T12 de predominio esclerótico, sin cambios. Tiroides aumentada de tamaño con algunos nódulos hipodensos bilaterales.
Impresión: Pequeños nódulos pulmonares estables en tamaño. Adenopatías paracardíacas y metástasis óseas sin cambios significativos.